TC DE TÓRAX

HALLAZGOS:
Tráquea y bronquios principales de configuración normal. Enfisema parasepta y centroacinar de predominio en ambos vértices pulmonares. Tenues densidades nodulares centrolobulillares en los lobulos superiores. No se identifican masas pulmonares ni imágenes de condensación. Nódulo de 3 mm. en el segmento lateral del lóbulo medio. Existe otro nódulo, este calcificado de 2 mm. en el segmento superior del lóbulo inferior izquierdo. No se observa derrame pleural ni neumotórax. Aorta torácica, arteria pulmonar y troncos arteriales supraaórticos de configuración habitual. Existen algunas calcificaciones parietales a nivel de aorta torácica descendente. Corazón de tamaño normal sin evidencias de derrame pericárdico. No se identifican adenopatías mediastínicas.

IMPRESIÓN DIAGNÓSTICA:
Enfisema pulmonar. Las densidades centrolobulillares en los lobulos superiores posiblemente representas bronquiolitis respiratoria del fumador. Nódulo pulmonar derecho de naturaleza indeterminada que se sugiere controlar. Ateromatosis cálcica de aorta torácica.